Hallazgos:
Árbol tráqueo-bronquial principal permeable. Grandes vasos mediastínicos de trayecto y calibre normal. Pulmones bien insuflados, sin imágenes de condensación. Atelectasia subsegmentaria bibasales mayor a izquierda. No se observa derrame pleural. No se observa linfonodos mediastínicos aumentados de tamaño. Corazón de tamaño normal. No se observa derrame pericardico. Fractura de arco anterior de 1° costilla derecha. Nefrolitiasis izquierda, no obstructiva.

Impresión:
Fractura de aspecto anterolateral de 4-5-6-8° arcos costales derecho. Atelectasias subsegmentarias bibasales.